Hallazgos: Árbol tráqueo-bronquial principal permeable. Grandes vasos mediastínicos de trayecto y calibre normal. Ateromatosis calcica de la Aorta. Pulmones bien insuflados, sin imágenes de condensación. Pequeña imagen quística subpleural en el LII. Nódulos pulmonares estables en comparación a control anterior. No se observa derrame pleural. No se observa linfonodos mediastínicos aumentados de tamaño. Corazón de tamaño normal.
Impresión: Control de Ca de recto. Nódulos pulmonares, estables. Ateromatosis aortica.